ANTECEDENTES CLINICOS: Obs. Tu colédoco distal. No se cuenta con exámenes previos.
Impresión: Árbol traqueo-bronquial principal permeable. Engrosamiento difuso de las paredes bronquiales, con impactaciones mucosas en la vía aérea periférica, especialmente en el lóbulo inferior izquierdo. Atelectasia subsegmentaria basal izquierda. Tenues opacidades en vidrio esmerilado perihiliares y en el lóbulo inferior izquierdo. No se observa imágenes de condensación. Nódulos de 2 y 3 mm en el segmento basal lateral del lóbulo inferior izquierdo (imágenes 211 y 226). Superficies pleurales sin alteraciones, sin derrame. Corazón de tamaño normal. Leve derrame pericárdico. Grandes vasos mediastínicos de trayecto y calibre conservados. Ateromatosis parcialmente calcificada aorto-coronaria, con placas de superficie irregular en la aorta descendente supradiafragmática. No se observa linfonodos mediastínicos aumentados de tamaño. No se observa lesiones óseas traumáticas ni infiltrativas. Costillas cervicales bilaterales. Pequeño nódulo hipodenso en el lóbulo tiroideo izquierdo. Hernias diafragmáticas posteriores con contenido adiposo. IMPRESION TOMOGRAFICA: Pequeños nódulos pulmonares del lóbulo inferior izquierdo de naturaleza indeterminada. Tenue vidrio esmerilado pulmonar bilateral, de aspecto inflamatorio. Leve derrame pericárdico. Ateromatosis aortocoronaria. Pequeño nódulo hipodenso tiroideo izquierdo.